TC de tórax
Hallazgos: Árbol traqueobronquial principal permeable. Engrosamiento de paredes bronquiales con impactación mucosa distal de predominio bibasal mayor a derecha. Enfisema centro-acinar paraseptal bilateral de predominio en lóbulos superiores. Se observa nódulo bien delimitado en el segmento basal posterior del lóbulo inferior derecho de 9mm de diámetro. Se observa además algunas imágenes de aspecto cicatriciales con pérdida de volumen en el lóbulo superior e inferior izquierdo. Se observan adenopatías mediastínicas paratraqueales y paraesofágicas, la mayor de 12 mm a nivel paratraqueal inferior derecha. Corazón de tamaño en límite superior. Aorta torácica y tronco de arteria pulmonar de calibre conservado. Placas de ateroma calcificadas en aorta torácica y coronaria izquierda. Dos pequeños focos de engrosamiento pericárdico no nodulares, a nivel del apex y del tracto de salida, de hasta 6 mm de espesor. Leve derrame pericardico. Incidentalmente, se observa ginecomastia izquierda.
Impresión: Nódulo de aspecto indeterminado basal derecho. En el presente control no se identifica masa pulmonar. Mínimo engrosamiento pericárdico focal, no nodular inespecífico, asociado a leve derrame pericardico. Adenopatías mediastínicas, Enfisema pulmonar bilateral. Alteracion difusa de la vía aérea.